TOMOGRAFÍA COMPUTADA DE TÓRAX

HALLAZGOS:
Árbol tráqueo-bronquial principal permeable. Pulmones bien insuflados, con patron micronodular de distribución al azar, asociado a imágenes de árbol en brote. Algunos de estos nódulos confluyen y se asocian a engrosamiento interlobulillar formando imágenes nodulares mayores, en algunos casos con cavitaciones, En segmento lateral del lóbulo inferior izquierdo existe nódulo subpleral de aprox. 1cm de diámetro, con densidad de partes blandas (aprox. 50UH) Derrame pleural derecho laminar. No se observa linfonodos mediastínicos aumentados de tamaño. Grandes vasos mediastínicos de trayecto y calibre normal. Calcificaciones parietales del arco aórtico. Corazón de tamaño normal, sin derrame pleural. Calcificaciones de las a.coronarias.

IMPRESIÓN DIAGNÓSTICA:
Los hallazgos descritos son compatibles con TBC activa, con diseminación endobronquial y hematógena. Nódulo pulmonar izquierdo, de naturaleza indeterminada, que no parece guardar relación con las restantes anormalidades. Se sugiere controlar.